INFORME DE TC DE TÓRAX
HALLAZGOS: Extenso derrame pleural bilateral. Condensación y colapso de ambos lóbulos inferiores posiblemente por atelectasia pasiva. No es posible descartar neumonía asociada. Focos de condensación lobulillares parcialmente confluentes en lóbulo medio y ambos lóbulos superiores. compatibles con focos neumónicos. Cámaras cardíacas discretamente aumentadas de tamaño. Calcificaciones en las paredes aórticas y en arterias coronarias. No se observa neumotórax. Línea venosa con su extremo distal en vena cava superior. Sonda transesofágica avanzada hasta estómago.